Informe de TC de tórax
Hallazgos: Árbol traqueo-bronquial principal permeable. Engrosamiento de paredes bronquiales. Enfisema centrolobulillar de predominio en lóbulos superiores. Pulmones sin imágenes de condensación. Nódulo de 15 mm en la língula, lobulado y con gruesas calcificaciones en su espesor, de contornos bien delimitados y algunas áreas de baja atenuación. Se asocia a atelectasia subsegmentaria hacia la región inferior. Superficies pleurales y pericardio sin alteraciones. Corazón de tamaño normal. Ateromatosis calcificada aortica, vasos supraaorticos y coronarias. La arteria pulmonar mide 30 mm. Resto de grandes vasos mediastínicos de trayecto y calibre normales. Esqueleto torácico sin lesiones traumáticas ni infiltrativas evidentes. Espondilosis dorsal multisegmentaria. Nódulos tiroideos.
Impresión: Enfisema pulmonar. Nódulo pulmonar izquierdo, que podría corresponder a una lesión de benigna (hamartoma). Se sugiere controlar. Ateromatosis calcificada aortica, vasos supraaorticos y coronarias.